INFORME DE TC DE TÓRAX

HALLAZGOS:
Examen limitado por artefacto de movimiento respiratorio y adquisición en espiración. Árbol traqueo bronquial principal permeable, con escasas secreciones en tráquea superior. No se observan focos de condensación. Patrón en mosaico bilateral, con áreas de vidrio esmerilado de predominio a derecha, que podría estar dado por hipoinsuflación. Persiste área de menor densidad y oligohemia en el lóbulo superior izquierdo, posiblemente por bronquiolitis constrictiva. Mínimo enfisema pulmonar de predominio paraseptal. No se observan nódulos de aspecto sospechoso. Atelectasias bibasales. Derrame pleural izquierdo laminar. No se observa derrame pericárdico. Cámaras cardiacas aumentadas de tamaño. Calcificaciones coronarias y signos de revascularización miocárdica quirúrgica. Electrodos epicárdicos. Aumento de calibre del tronco de arteria pulmonar, mide 44 mm y se asocia a dilatación de las ramas principales. No se observan linfonodos mediastínicos aumentados de tamaño. Adenopatía hiliar derecha de hasta 13 mm. Placas ateromatosas cálcicas en arco aórtico y algunas en aorta descendente. Estructura ósea sin alteraciones relevantes. Alambres de esternotomía continuos. Sonda enteral con extremo distal en región astral gástrica.

IMPRESIÓN DIAGNÓSTICA:
Signos de hipertensión pulmonar. Mínimo derrame pleural izquierdo. Ateromatosis aórtica y coronaria. Cardiomegalia. Adenopatía hiliar derecha, inespecífica.